TC DE TÓRAX
HALLAZGOS: Árbol traqueo-bronquial principal permeable. Pulmones sin imágenes de condensación ni nódulos pulmonares mayores de 5 mm. Persiste leve enfisema paraseptal. Superficies pleurales y pericárdica sin alteraciones. Corazón de tamaño normal. Grandes vasos mediastínicos de trayecto y calibre normales. No se observa linfonodos mediastínicos aumentados de tamaño. Menor densidad ósea del esqueleto torácico, sin lesiones destructivas ni infiltrativas evidentes.
IMPRESIÓN: Examen sin evidencias de diseminación de primario tratado. Leve enfisema pulmonar, sin cambios.